Hallazgos: Examen técnicamente adecuado con suficiente densidad de contraste a nivel del tronco de la arteria pulmonar. Defecto de llene en rama segmentaría para el segmento basal lateral del lóbulo inferior derecho compatible con trombo. El tronco de la arteria pulmonar es de calibre conservado, mide hasta 26 mm. La relación del VD/VI es menor a 1. Corazón de tamaño normal. Leve derrame pericárdico. Aorta y vasos supraaórticos permeables, de calibre conservado. Como variante anatómica la arteria carótida común izquierda nace desde el tronco braquiocefálico derecho. En el mediastino medio-superior se identifica una masa con densidad partes blandas de bordes bien definidos, de 46 x 46 x 40 mm en sus diámetros transverso, anteroposterior y cefalocaudal, con presencia de algunas pequeñas calcificaciones, sin áreas quísticas ni claro componente graso adenopatías mediastínicas, paratraqueales inferiores derechas de hasta 12 mm de diámetro menor, paraaórtica de hasta 10 mm. con una calcificación en su interior. Derrame pleural leve a izquierda. No se observa derrame pleural derecha. Árbol traqueobronquial principal permeable. Atelectasia pasiva parcial del lóbulo inferior izquierdo. Áreas parcheadas de vidrio esmerilado peribroncovasculares, de predominio en lóbulo superior derecho, inespecíficas. Nódulo calcificado de 3 mm en el segmento anterior del lóbulo superior derecho, benigno. Incidentalmente se observan al menos cuatro lesiones focales hepáticas hipodensas de hasta 16 mm. De los cuerpos vertebrales de 37 y de 9 se identifica alteración de trabeculado habitual, con aspecto de hemangioma
Impresión: Tromboembolismo pulmonar subsegmentario del lóbulo inferior derecho, sin signos de sobrecarga de cavidades derechas. Masa del mediastino medio-superior, con presencia algunas calcificaciones, asociada a adenopatías mediastínicas. Leve derrame pericárdico. Derrame pleural izquierdo leve, asociado a atelectasia pasiva parcial del lóbulo inferior izquierdo. Lesiones focales hepáticas. Se sugiere estudio dirigido.